Hallazgos: Vía aérea principal permeable. Imágenes de relleno alveolar y en vidrio esmerilado bilaterales, algunas de morfología nodular y con patrón perilobulillar, que no han variado en distribución pero han disminuido levemente de tamaño, especialmente en los lóbulos inferiores. El compromiso fibrótico bibasal no presenta cambios significativos. Nódulo parcialmente calcificado de 5 mm en segmento apical del lóbulo superior derecho, sin cambios. No se observa nódulos sospechosos. Superficies pleurales y pericárdicas sin alteraciones. Corazón de tamaño normal. Grandes vasos mediastínicos de trayecto y calibre conservados. El tronco de la arteria pulmonar mide 23 mm y la aorta ascendente mide 30 mm. No se observan linfonodos mayores a 10 mm. Esqueleto sin lesiones destructivas.
Impresión diagnóstica: Enfermedad pulmonar difusa con elementos de fibrosis en contexto de colagenopatía, que ha disminuido discretamente respecto a examen previo.